INFORME DE TC DE TÓRAX
HALLAZGOS: Árbol traqueo-bronquial principal permeable. Discreto engrosamiento de la pared bronquial. No identifico imágenes de condensación. No se aprecian variaciones en el nódulo sólido del segmento lateral del lóbulo medio, actualmente mide 10 mm (imagen 152), sin embargo el nódulo del segmento apicoposterior mencionado en el estudio previo se aprecia de menor tamaño, actualmente mide 4 mm (imagen 72) y en el estudio previo medía 11 mm. No han aparecido nuevos nódulos sospechosos. Dos pequeños granulomas calcificados en el segmento anterior del lóbulo derecho y en el segmento superior del lóbulo inferior izquierdo, benignos. Superficies pleurales y pericardio sin alteraciones. Corazón de tamaño normal. Grandes vasos de calibre y trayecto conservados. Ateromatosis parcialmente calcificada del arco aórtico, de la aorta descendente, de las arterias coronarias y del origen de los troncos supraaórticos, algunas partes presenta superficie irregular. No se identifican linfonodos mediastínicos aumentado de tamaño. Esqueleto torácico sin lesiones óseas traumáticas ni destructivas evidentes. Espondilosis dorsal multisegmentaria.
IMPRESIÓN: Control de compromiso metastásico pulmonar de cáncer de útero, con menor tamaño del nódulo pulmonar izquierdo, sin cambios en el nódulo pulmonar derecho. No han aparecido nuevas lesiones. Ateromatosis aortocoronaria.